TC de tórax

Descripción de hallazgos:
Árbol tráqueo bronquial principal permeable. No se observan focos de condensación. Nódulo subsolido en el segmento anterior del LSD sin cambios (imagen 106). Nodulo solido en el lóbulo medio sin cambios (imagen 127). No se observa derrame pleural ni neumotórax. Cámaras cardíacas de tamaño normal. Vasos mediastínicos de calibre normal. No se identifican linfonodos mediastínicos aumentados de tamaño. Cambios postquirúrgicos de gastrectomía total con anastomosis a nivel de esófago distal supra-diafragmático, sin cambios. Esqueleto sin alteraciones.

Impresión diagnóstica:
Nódulos pulmonares estables.